TOMOGRAFÍA COMPUTADA DE TÓRAX

HALLAZGOS:
Árbol traqueobronquial principal permeable. En el parénquima pulmonar se observa innumerables focos de relleno alveolar, caracterizados por aumento de la densidad radiológica, mal delimitados, algunos con densidad sólida y otros en vidrio esmerilado distribuidos en ambos campos pulmonares y que con respecto a examen previo no han presentado variaciones significativas. Se observa elementos radioopacos de sutura a nivel de lóbulo superior derecho y plano cisural derecho. No se observa derrame pleural. En el mediastino no se demostró adenopatías, los grandes vasos mantienen calibre y trayecto normal. Corazón de tamaño normal. No observo alteraciones pericárdicas. No se demostró lesiones óseas.

IMPRESIÓN DIAGNÓSTICA:
Control de Ca bronquioalveolar, sin variaciones significativas respecto a estudio previo.